Informe de TC de tórax

Descripción de hallazgos:
Vía aérea principal permeable. Traqueocele derecho. Engrosamiento parietal difuso de bronquios principales y segmentarios, asociado a algunas bronquiectasias en lóbulo medio e inferior derecho. Algunas impactaciones mucosas bronquiales periféricas. Cambios postquirúrgicos de toracoplastia superior derecha. Cambios fibróticos en el segmento superior del lóbulo inferior derecho, con algunas bronquiolectasias asociadas. Enfisema pulmonar y quistes aéreos bilaterales, más numerosos en pulmón derecho, con predominio superior, el mayor de ellos mide 38 mm y se encuentra en el segmento basal posterior del lóbulo inferior derecho. El nódulo del segmento anterior del lóbulo superior izquierdo mide actualmente 15 mm, sin cambios significativos. No se observan focos de condensación. No se observa derrame pleural ni pericárdico. Corazón de tamaño normal. Calcificaciones coronarias y de la válvula aórtica. Calcificaciones parietales aórticas. No se observa adenopatías del mediastino. No se observa lesión ósea destructiva en esqueleto torácico. Dilatación difusa del conducto de Wirsung, de hasta 7 mm, presente en estudio previo. Lesión de aspecto quística renal derecha de 31 mm.

Impresión:
Control del nódulo pulmonar del lóbulo superior izquierdo, sin cambios significativos respecto a examen previo. Resto sin variaciones significativas.